TC de tórax

Hallazgos:
Traquea y bronquios permeables, de calibre conservado. Parénquima pulmonar sin focos de condensación. Nódulo de 4 mm en el lóbulo medio (imagen 100) y nódulo de 3 mm en el segmento lingular inferior (imagen 94). Pequeño nódulo subpleural en el lóbulo medio (imagen 85). No se observa derrame pleural. Grandes vasos del mediastino de trayecto y calibre conservado. Corazón de tamaño normal. Discreta cantidad de líquido pericárdico. No se observan adenopatías hiliares o mediastínicas. No se observan lesiones óseas.

Impresión:
Pequeños nódulos pulmonares de naturaleza indeterminada.